Hallazgos: Árbol traqueo bronquial principal permeable. Dos nódulos calcificados del lóbulo inferior derecho, de aspecto benigno. No observo áreas de condensación ni signos de compromiso intersticial. En el mediastino se ve adenopatías subcarinales, en ambas cadenas mamarias internas, paraesofágicas, y paraaórticas. También hay adenopatías en el espesor de los paquetes adiposos epipericárdicos derecho e izquierdo, aquel ubicado a la derecha corresponde a la adenopatía de mayor tamaño y tiene un diámetro corto de 16 mm. No observo derrame pleural. Engrosamiento pericárdico anterior que alcanza un espesor de 8 mm ¿derrame localizado? Grandes vasos mediastínicos de calibre conservado. No observo alteraciones tomográficas del esófago torácico.
Impresión diagnóstica: Múltiples adenopatías mediastínicas en cadenas mamarias internas y paracardíacas. Engrosamiento focalizado del plano pericárdico ¿derrame?